TC de tórax
Hallazgos: Arbol traqueo-bronquial principal permeable. Pulmones adecuadamente insuflados, sin imágenes de condensación. Nódulo subpleural de 2 mm en segmento anterior del lóbulo superior derecho. Superficies pleurales y pericardio sin alteraciones. Corazón de tamaño normal. Grandes vasos mediastínicos de trayecto y calibre normales. Ateromatosis cálcica aórtica y de arterias coronarias. No se observan linfonodos mediastínicos aumentados de tamaño. Esqueleto torácico sin lesiones.
Impresión diagnóstica: Nódulo sólido subpleural en lóbulo superior derecho de carácter indeterminado. Ateromatosis cálcica aórtica y de arterias coronarias.